Tomografía computada de tórax

Hallazgos:
Tubo endotraqueal bien situado, con su extremo distal a 3.7 cm de la carina. Parcial ocupación de los bronquios principales por secreción, con completa obliteración del bronquio para el lóbulo inferior izquierdo. Sonda enteral con extremo distal en el fondo gástrico. Línea venosa central con su extremo en aurícula derecha. Condensación bibasal y banda atelectásica subsegmentaria del segmento anterior del lóbulo superior derecho. No identifico derrame pleural ni neumotórax. Cavidades cardiacas de tamaño normal. No se observa derrame pericárdico. Aorta de trayecto y calibre habitual con algunas placas de ateroma cálcico a nivel del cayado. No se observan linfonodos mediastínicos aumentados de tamaño.

Impresión:
Focos de condensación bibasales. Ocupación de lúmenes bronquiales por secreciones según lo descrito.